Informe de TC de tórax

Hallazgos:
Aorta torácica permeable, de calibre y trayecto conservados en todos sus segmentos. No se identifican placas de ateroma, flap de disección ni hematoma parietal. Las medidas de la raíz aórtica son: Anillo 20 mm. Senos 28 mm. Unión seno tubular 25 mm. La aorta ascendente tubular mide 28 mm. Arco aórtico de calibre normal, como variante tiene origen independiente de la vertebral izquierda directo del arco. Troncos supraaórticos permeables y de calibre normal. Tronco de la arteria pulmonar de calibre normal, mide 26 mm de diámetro. No se identifican trombos en sus ramas principales. Corazón de tamaño normal, no se observa derrame pericárdico. Linfonodos mediastínicos de tamaño normal. Superficies pleurales sin alteraciones. Árbol traqueo-bronquial principal permeable. Pulmones adecuadamente insuflados, sin imágenes de condensación ni nódulos sospechosos. Imágenes lineales subpleurales posteriores bilaterales, posiblemente atelectasias. Esqueleto torácico sin lesiones traumáticas ni infiltrativas evidentes. Nódulo tiroideo derecho de 16 mm. Quiste renal derecho de aspecto simple. Pequeña lesión hepática quística en el segmento III.

Impresión:
Examen sin evidencias de disección aórtica. Nódulo tiroideo derecho.